Descripción de hallazgos: Pulmones bien insuflados. Tráquea y bronquios principales, permeables, de calibre y trayecto conservado. Algunas secreciones en el lumen de la tráquea. Grandes vasos mediastínicos de calibre y trayecto normales. La aorta ascendente mide 35 mm., la aorta descendente mide 25 mm. El tronco de la arteria pulmonar mide 29 mm. No se observan las adenopatías mediastínicas. Corazón de tamaño normal. No se observa derrame pericárdico. Bandas atelectásicas subsegmentarias bibasales. Banda atelectásica ápico posterior izquierda, de aspecto cicatricial. Engrosamiento de pared bronquial bilateral, de predominio lobulos superiores. Dilatacion cilíndrica de bronquios segmentarios de ambos lobulos superiores, algunos de los cuales presentan imágenes sugerentes de impactación mucosa. En el segmento basal lateral del lobulo inferior izquierdo se observa un foco de aumento de densidad centrolobulillar. No se observa derrame pleural ni neumotórax. En cortes altos del abdomen se observa una lesión de aspecto quistico en segmento III hepático, de 2,3 cm de diámetro. Colelitiasis.
Impresión: Bronquiectasias cilíndricas segmentarias, de ambos lobulos superiores. Foco de aumento de densidad centrolobulillar basal izquierdo que puede corresponder a foco inflamatorio infeccioso. Colelitiasis